Tomografía computada de tórax
Descripción de hallazgos: Vía aérea central permeable. No se identifican imágenes de condensación. No se observan nódulos pulmonares mayores de 5 mm con Pequeño nódulo en segmento superior del lóbulo inferior derecho de 4 mm, inespecífico. Nódulo calcificado basal derecho de 4 mm y otro apical derecho de 5 mm parcialmente calcificado, posiblemente benignos. Grandes vasos mediastínicos de calibre y trayecto conservados. Superficies pleurales y pericardio sin alteraciones. Corazón de tamaño normal. No se identifican adenopatías mediastínicas. Esqueleto torácico sin lesiones infiltrativas evidentes.
Impresión: Examen sin hallazgos patológicos significativos.